TC de tórax

Hallazgos:
Examen técnicamente adecuado, con buena opacificación de la arteria pulmonar y sus ramas. No se observan defectos de llene en el árbol arterial pulmonar compatibles con trombos. Tronco de la arteria pulmonar aumentada de diámetro, mide 36 mm, asociado a dilatación de las arterias pulmonares segmentarias. Corazón de tamaño normal. Grandes vasos mediastínicos de trayecto normal. Ateromatosis aórtica y en arterias coronarias. Árbol traqueo-bronquial principal permeable. Opacidades en vidrio esmerilado de predominio basal derecho asociado a engrosamiento septal, que pueden corresponder a edema intersticial. Atelectasia basal posterior izquierda. Derrame pleural bilateral mayor a izquierda. Tubo de drenaje pleural derecho. Superficies pleurales y pericardio sin alteraciones. No se observan linfonodos mediastínicos aumentados de tamaño. Linfonodos hiliares izquierdos calcificados. Esqueleto torácico sin lesiones infiltrativas evidentes. Secuelas de fracturas costales derechas, sin cambios.

Impresión:
Examen sin evidencias de tromboembolismo pulmonar. Algunos signos de edema pulmonar. Derrame pleural izquierdo asociado a atelectasia pulmonar adyacente. Aumento del calibre de la arteria pulmonar.